Informe de TC de tórax
Hallazgos: Tráquea y bronquios principales permeables. Cánula traqueal bien situada. Leve engrosamiento traqueal superior sin cambios. No han aparecido imágenes de condensación ni nódulos sospechosos. Estabilidad del leve enfisema pulmonar. No se observa derrame pleural ni pericárdico. Corazón de tamaño normal. Calcificaciones coronarias. Grandes vasos mediastínicos de trayecto y calibre normales. Placas de ateroma mixtas aórticas. No se observan linfonodos mediastínicos aumentados de tamaño. Esqueleto torácico sin lesiones de aspecto agresivo. Esclerosis del aspecto anterior del tercer arco costal izquierdo, sin cambios.
Impresión: Sin evidencia de diseminación torácica. Resto sin cambios significativos.